TC de tórax
ANTECEDENTES CLINICOS: Hepatocarcinoma Árbol tráqueo-bronquial principal permeable. Grandes vasos mediastínicos de trayecto y calibre normal. Pulmones bien insuflados, sin sombras de condensación ni nódulos. No se observa derrame pleural. No se observa linfonodos mediastínicos aumentados de tamaño. Corazón de tamaño normal. Imagen cistoidea de borde esclerótico en la cabeza humeral izquierda de aspecto no agresivo, sin cambios.